HALLAZGOS:
Tráquea y bronquios principales permeables. Dilatación bronquial y bronquilectasias cilíndricas superiores bilaterales, sin cambios. No se observan focos de condensación. Nódulos pulmonares calcificados bilaterales, de aspecto benigno, sin cambios. Pequeña área de retículo subpleural en segmento lateral del lóbulo medio, inespecífico. Engrosamiento pleuroparenquimatoso apical bilateral, sin cambios. Aumento del derrame pleural bilateral, actualmente moderado. Corazón de tamaño normal. Calcificaciones en el plano valvular mitral y en la región sinusal aórtica. No se observa derrame pericárdico. Dilatación aneurismática de la aorta ascendente de hasta 37 mm y descendente hasta 33 mm. Dilatación aneurismática focal de una arteria bronquial de hasta 3,5 mm. Grandes vasos mediastínicos permeables. Tronco pulmonar de calibre conservado. Ateromatosis aórtica. Marcada disminución calibre de la desembocadura de las venas subclavia y yugular derechas, con extensión hacia el del tronco braquiocefálico derecho, con calibre filiforme en sus porciones más críticas. Área de estenosis intermitentes en vena innominada y subclavia izquierda, de menor magnitud. Reservorio de quimioterapia pectoral derecho con catéter con extremo distal en vena cava superior. No se identifican linfonodos mediastínicos, hiliares ni axilares aumentado de tamaño. Pequeño nódulo tiroideo izquierdo de 2,5 mm. No se observan lesiones óseas de aspecto agresivo.

IMPRESIÓN:
Aumento del derrame pleural, actualmente moderado. Estenosis venosas centrales en los territorios descritos. Leve dilatación de la aorta ascendente y descendente. Ateromatosis aórtica. Degeneración esclerótica de la válvula mitral.